TC de tórax
Hallazgos: Vía aérea principal permeable. Nódulo peribroncovascular del segmento basal anteromedial del lóbulo inferior izquierdo que ha disminuido de tamaño respecto a examen previo de 9 a 7 mm (imagen 215). Nódulo sólido de 6mm, en la periferia del segmento superior de lóbulo inferior derecho, que no presenta cambios respecto a examen previo (195). No se observan focos de condensación. Líquido laminar pleural asociado a atelectasia basal posterior izquierda residual, sin cambios. No se observa derrame pericárdico. Calcificaciones en arterias coronarias. Grandes vasos mediastínicos permeables. Flap de disección aórtica conocido estable, sin variaciones en su extensión ni calibre en comparación con examen previo. Cambios postquirúrgicos de reemplazo valvular aórtico- aorta ascendente. Corazón de tamaño normal. No se observa adenopatías. Esqueleto torácico sin lesiones infiltrativas. Alambres de esternotomía continuos. Reservorio de quimioterapia y catéter venoso central derecho en vena cava superior.
Impresión diagnóstica: Nódulo en seguimiento en el lóbulo inferior izquierdo, con disminución de tamaño. Resto del examen sin variaciones.